INFORME DE TC DE TÓRAX
DESCRIPCIÓN DE HALLAZGOS: Tráquea y bronquios principales permeables. Contenido hipodenso en los bronquios segmentarios y subsegmentarios anteriores y apicales del lóbulo superior derecho. No se observa imágenes de condensación. Pequeñas opacidades en vidrio esmerilado apicales derechas de aspecto residual. El resto de compromiso alveolar descrito en el examen previo se ha resuelto. Pequeño nódulo en vidrio esmerilado basal posterior derecho, de 5 mm, sin cambios. Ha aparecido un nódulo sólido de 8 mm en el segmento superior del lóbulo inferior izquierdo (imagen 193), con leve retracción parénquima adyacente. Atelectasias en banda de aspecto crónico en lóbulo medio, língula y bibasales. Leve enfisema pulmonar centroacinar. No se observa derrame pleural. Grandes vasos mediastínicos permeables. Dilatación de la aorta ascendente, mide 44 mm. Ateromatosis calcificada aórtica. Corazón de tamaño normal, no se observa derrame pericárdico. No se identifica linfonodos mediastínicos aumentados de tamaño. Esqueleto torácico sin lesiones destructivas. Cambios degenerativos vertebrales multisegmentarios. Acuñamiento de T11.
IMPRESIÓN: Resolución casi completa del compromiso alveolar derecho. Ocupación bronquial posiblemente por secreciones segmentaria y subsegmentaria en el lóbulo superior derecho. Aparición de un nódulo sólido en el lóbulo inferior izquierdo, de naturaleza indeterminada. Resto del estudio sin cambios significativos.